Informe de TC de tórax
Descripción de hallazgos: Árbol traqueo-bronquial principal permeable, con algunas secreciones. Leve y difuso engrosamiento de la pared bronquial. Bronquiectasias aisladas en el lóbulo superior derecho. No se observa focos de condensación ni nódulos sospechosos. Leve enfisema pulmonar centrolobulillar y paraseptal, junto a pequeños quistes aéreos de pared fina. Focos de atenuación en vidrio esmerilado parcheados, de predominio periférico, ubicados en lóbulos superiores, algunos en relación a áreas de enfisema. En segmentos basales del lóbulo inferior derecho se observa algunas opacidades reticulares finas con pequeños quistes aéreos y bronquiolectasias por tracción. No se observa panalización. Atelectasia en banda en el lóbulo inferior izquierdo. No se observa derrame pleural. Engrosamientos pleurales bibasales de hasta 10 mm espesor en el segmento superior del lóbulo inferior derecho. Corazón de tamaño normal. Calcificaciones coronarias. Pericardio sin alteraciones. Grandes vasos mediastínicos permeables. Algunas placas ateromatosas calcificadas en aorta. Adenopatías mediastínicas subaórtica, subcarinal y paratraqueal inferior derecha, la de mayor tamaño de 12 mm. Adenopatías hiliares, la mayor a derecha de 13 mm. Leve y difuso aumento de tamaño de la glándula tiroides. Esqueleto torácico sin evidencia lesiones traumáticas ni destructivas.
Impresión: Enfisema pulmonar y focos parcheados de vidrio esmerilado bilaterales, pueden estar en contexto de enfermedad pulmonar relacionada a tabaco. El vidrio esmerilado también puede reflejar cuadro inflamatorio sobreagregado. Fibrosis focal basal en el lóbulo inferior derecho. Adenopatías mediastínicas e hiliares. Ateromatosis aortocoronaria. Bocio difuso. Engrosamientos pleurales bibasales, inespecíficos